Hallazgos:
Árbol tráqueo-bronquial principal permeable. Grandes vasos mediastínicos de trayecto y calibre normal. Pulmones bien insuflados, sin imágenes de condensación ni nódulos. Bandas atelectásicas basales izquierdas. No se observa derrame pleural. No se observa linfonodos mediastínicos aumentados de tamaño. Corazón de tamaño normal. Se observa rasgo de fractura oblicuo en la unión del tercio proximal y medio de la clavícula izquierda, no desplazada, con una distracción de los fragmentos óseos de 2 mm.

Impresión:
Fractura de clavícula izquierda, en unión de tercio proximal y medio, no desplazada.